ANTECEDENTES CLINICOS: Shock séptico. Moderado derrame pleural bilateral, asociado a condensación atelectásica gravitatorio dependiente de ambos lóbulos inferiores. Arbol tráqueo bronquial principal permeable. Tubo traqueal bien posicionado. En resto del parénquima no observo focos de condensación. Persisten nódulos pulmonares descritos en estudio previo. Aorta y arteria pulmonar de calibre normal. Silueta cardiaca levemente aumentada de tamaño. Vena ácigos prominente.
Impresión: Derrame pleural bilateral, condensación bibasal asociada